DESCRIPCIÓN DE HALLAZGOS: Artefacto por movimiento respiratorio y adquisición en espiración, que degrada la calidad de imagen. Árbol traqueo-bronquial principal permeable. Pulmones sin imágenes de condensación ni nódulos sospechosos. Persisten sin cambios las áreas de retículo subpleural y pequeñas bronquielectasias por tracción adyacente a osteofitos prominentes de la columna dorsal descritas. Superficies pleurales sin alteraciones. Corazón de tamaño normal. No se observa derrame pericárdico. Calcificaciones coronarias. Tronco de la arteria pulmonar de calibre normal, mide 29 mm de diámetro, restantes vasos mediastínicos de trayecto y calibre normales. Calcificaciones aórticas. No se observa linfonodos mediastínicos aumentados de tamaño. Esqueleto torácico sin lesiones traumáticas ni infiltrativas evidentes. Cambios degenerativos de la columna dorsal.
IMPRESIÓN DIAGNÓSTICA: Ateromatosis aortocoronaria.